Informe de TC de tórax
Hallazgos: Vía aérea principal permeable. No se observa focos de condensación. Discreto engrosamiento de las paredes bronquiales bilateral. Pequeño nódulo pulmonar de 2 mm. en segmento anterior de lóbulo superior derecho, sin variaciones. Tenue patron de atenuación en mosaico en ambas bases pulmonares, sin cambios. No se observa derrame pleural. Grandes vasos mediastínicos de calibre conservado, con placas de ateroma calcificadas parietales aórticas y en troncos supraaórticos. Reservorio de quiomioterapia en pared torácica anterior izquierda con catéter con extremo en vena cava superior. Corazón de tamaño conservado. Ha aparecido leve derrame pericárdico. Hernia hiatal por deslizamiento. Linfonodos supraclaviculares bilaterales, pre-vasculares, para-traqueales superiores e inferiores bilaterales, subcarinales, periesofágicos, para cardíacos bilaterales e hiliares derechos aumentados de tamaño hasta 12 mm., de mayor tamaño que en examen previo y en la región hiliar derecha, previamente no visualizados. Imagen esclerótica en cuerpo vertebral T11 sugerente de implante secundario.
Impresión diagnóstica: Adenopatías supraclaviculares, mediastínicas bilaterales e hiliares derechas, de mayor tamaño que en examen previo. Imagen esclerótica en cuerpo vertebral T11 sugerente de implante secundario Ateromatosis cálcica aórtica, de tronco supraaórticos y de arterias coronarias. Leve derrame pericárdico de reciente aparición.